Tomografía computada de tórax

Hallazgos:
Aorta torácica de calibre y trayecto conservados en todos sus segmentos. No se observa engrosamientos parietales, hematoma intramural ni flap de disección. Orígenes de los troncos supraaórticos permeables y de calibre conservado. No se observa dilatación de arterias bronquiales. Tronco de la arteria pulmonar de calibre normal, mide 25 mm de diámetro. Corazón de tamaño normal. No se observa linfonodos mediastínicos mayores a 10 mm. No se observa derrame pleural ni pericárdico. Árbol traqueo-bronquial principal permeable. Contenido endobronquial con aspecto de secreciones en los bronquios segmentarios y subsegmentarios del lóbulo superior derecho. Foco de condensación mal definido en segmento apical del lóbulo superior derecho, asociado a opacidades en vidrio esmerilado adyacentes. Tenue vidrio esmerilado en el lóbulo medio. No se observa nódulos de aspecto sospechoso. Esqueleto torácico sin lesiones traumáticas ni infiltrativas. Dilatación de vía biliar intra y extrahepática hasta 10 mm en el colédoco. Pequeños quistes renales bilaterales.

Impresión:
Foco de condensación en el lóbulo superior derecho, posiblemente de origen inflamatorio - infeccioso. El vidrio esmerilado asociado puede corresponder a áreas de hemorragia alveolar. Leve dilatación de vía biliar intra y extrahepática.